Informe de TC de tórax
Hallazgos: Árbol tráqueo-bronquial principal permeable. Grandes vasos mediastínicos de trayecto y calibre normal. Pulmones bien insuflados, sin sombras de condensación. Engrosamiento paracisural derecho de aspecto cicatricial, asociado a nódulo completamente calcificado, de aspecto benigno. Imágenes lineales de aspecto residual en el segmento apicoposterior del lóbulo superior izquierdo. No se observa derrame pleural. No se observa linfonodos mediastínicos aumentados de tamaño. Corazón de tamaño normal. Pequeña hernia diafragmática posterior derecha, con contenido adiposo.
Impresión: Nódulo pulmonar derecho, de aspecto benigno.